Informe de TC de tórax

Hallazgos:
Árbol traqueo-bronquial principal permeable. Bronquiectasias varicosas en el segmento anterior del lóbulo superior izquierdo. Nódulo pulmonar sólido en el segmento posterior del lóbulo superior derecho, que mide 18 x 23 x 31 mm en sus ejes mayores, de bordes espiculados, con una atelectasia subsegmentaria adyacente. Nódulo sólido de 10 mm en segmento apicoposterior del lóbulo superior izquierdo (imagen 128). Área de opacidad en vidrio esmerilado del segmento posterior del lóbulo superior derecho. Atelectasias subsegmentarias en el lóbulo medio y lóbulo superior izquierdo. Atelectasias pasivas de los segmentos posteriores del lóbulo inferior derecho. No se observan imágenes de condensación. Derrame pleural moderado a derecha. Superficie del pericardio sin alteraciones. Corazón de tamaño normal. Grandes vasos mediastínicos de trayecto y calibre normales. Ateromatosis calcificada de las arterias coronarias, aorta y vasos supraaórticos. Adenopatías hiliares derechas. Adenopatía de 11 mm paratraqueal superior derecha. Lesiones osteolíticas en el aspecto anterior de los cuerpos vertebrales T8 y T9. acuñamiento anterior de la plataforma vertebral superior de T12.

Impresión diagnóstica:
Nódulo sólido pulmonar en el lóbulo superior derecho, de aspecto neoplásico, Nódulos pulmonares izquierdo probablemente implantes secundarios y asociado a adenopatías hiliares ipsilaterales y mediastínicas Lesiones osteolíticas en vértebras dorsales. Moderado derrame de pleural derecho. Ateromatosis calcificada de las arterias coronarias, aorta y vasos supraaórticos.